Informe de TC de tórax
Hallazgos: Tráquea y bronquios principales de calibre conservado y permeables. Tronco de la arteria pulmonar, arco aórtico y vasos supraaórticos de calibre conservado y permeable. Cavidades cardiacas de tamaño normal. No se observa derrame pericárdico. No se observa adenopatías mediastínicas. Parénquima pulmonar de adecuada congruencia. No se observan nódulos ni condensaciones. Fenómenos hipo ventilatorios en ambos lóbulos inferiores. No se observa derrame pleural ni neumotórax.
Impresión: Examen sin hallazgos significativos.